TC de tórax

Hallazgos:
Se observa by pass desde la aorta ascendente hacia la aorta descendente por detrás de la aurícula izquierda. No se observa filtración de medio de contraste a través de la anastomosis. El muñón de aorta descendente distal a la coartación se llena de contraste a través de colaterales. Su extremo distal se observa parcialmente trombosado. El los cortes sin medio de contraste se observa una zona hiperdensa, focal en relación al extremo distal de este muñón aórtico. No es posible precisar si corresponde a hematoma o material de sutura. Derrame pleural izquierdo de cuantía importante, con abundantes imágenes hiperdensas espontáneas en su espesor, compatibles con coágulos. Cámaras cardíacas aumentadas de tamaño. Prótesis valvular mitral. Arbol tráqueo bronquial permeable. Bandas atelectásicas en las bases pulmonares. Septos engrosados en las bases lo que puede indicar algún grado de congestión pulmonar. Suturas metálicas esternales.